TC de tórax

Hallazgos:
Árbol tráqueo-bronquial principal permeable. Grandes vasos mediastínicos de trayecto y calibre normal. Calcificación parietal aórtica, de subclavia izquierda y coronaria. Pulmones bien insuflados, sin imágenes de condensación. Pequeño nódulo de 6 mm en segmento basal posterior izquierdo. Granulomas calcificados en el lóbulo inferior izquierdo. No se observa derrame pleural. No se observa linfonodos mediastínicos aumentados de tamaño. Corazón con aumento de tamaño de las cavidades izquierdas y cavidades derechas pequeñas. Gruesas calcificaciones en el anillo de la válvula mitral. Calcificaciones gruesas en la válvula aórtica.

Impresión:
Corazón con cavidades izquierdas aumentadas de tamaño. Valvulopatía aórtica y posiblemente mitral. Nódulo pulmonar izquierdo de naturaleza indeterminada. Ateromatosis cálcica parietal aórtica, de subclavia izquierda y coronarias.